DESCRIPCIÓN DE HALLAZGOS:
Tráquea y bronquios principales permeables. En el parénquima pulmonar no observo signos de compromiso intersticial, masas ni nódulos pulmonares. No observo derrame pleural. En el mediastino no hay evidencias de adenopatías. La aorta y la arteria pulmonar son de calibre normal, hay moderada ateromatosis de la aorta torácica, principalmente a placas no calcificadas. Corazón de tamaño normal, no hay alteraciones pericárdicas.

IMPRESIÓN:
Exámenes sin evidencias de extensión intra-torácica de su enfermedad de base.